TC de tórax
Descripción de hallazgos: Vía aérea central permeable. Pequeña área de vidrio esmerilado en la periferia del segmento ápico posterior izquierdo, de aspecto inespecífico. Enfisema pulmonar de predominio centro lobulillar, mayor en los lóbulos superiores. Pequeño nódulo de 2 mm en la periferia de segmento basal lateral del lóbulo inferior izquierdo, sin cambios. No se observan focos de condensación. Cambios post quirúrgicos y elementos de sutura en el lóbulo inferior izquierdo. Grandes vasos de trayecto y calibre conservado. Placas de ateroma calcificadas en la pared aórtica. Corazón de tamaño normal. Pericardio sin alteraciones. Linfonodos hiliares y mediastínicos normales. No se identifican lesiones óseas.
Impresión diagnóstica: Examen sin hallazgos sugerentes de recidiva o diseminación secundaria de su enfermedad de base. Pequeña área en vidrio esmerilado en lóbulo superior izquierdo, de aspecto inespecífico. Enfisema pulmonar.